TC de tórax
Hallazgos: Árbol traqueo-bronquial principal permeable. Condensación en los segmentos basales posteriores de ambos lóbulos inferiores, de mayor magnitud a izquierda. Opacidades en vidrio esmerilado periféricas bilaterales mayores a izquierda. No se identifican nódulos mayores de 4 mm. Superficies pleurales y pericardio sin alteraciones. Corazón aumentado de tamaño normal. Tronco de la arteria pulmonar aumentada de calibre, mide hasta 32 mm de diámetro. El resto de los grandes vasos mediastínicos son de trayecto y calibre normales. No se observan linfonodos mediastínicos aumentados de tamaño. Cambios degenerativos en cuerpos vertebrales visibles. Acentuación de la cifosis dorsal.
Impresión: Condensación de los segmentos basales posteriores de ambos lobulos inferiores de mayor magnitud a izquierda, lo que puede estar en el contexto de un cuadro inflamatorio infeccioso, posiblemente neumonía por aspiración. Cardiomegalia. Aumento del calibre de la arteria pulmonar.